Tomografía computada de tórax

Descripción de hallazgos:
Se logra adecuada opacificación de la arteria pulmonar, la que se observa de calibre en límite máximo a nivel del tronco. No se observan defectos de llene endoluminales sugerentes de trombos. Vasos mediastínicos de configuración habitual. No se observa linfonodos mediastínicos aumentados de tamaño. Imágenes cálcicas en el hilio izquierdo, que pueden corresponder a linfonodos calcificados. Vía aérea principal permeable. Pulmones regularmente insuflados, a nivel de la base pulmonar izquierda se identifican signos de disminución de volumen y un foco de condensación parenquimatosa de base pleural. Corazón aumentado de tamaño con relación entre ventrículo derecho y ventrículo izquierdo mayor a 1. No hay signos de derrame pericárdico. Calcificaciones parietales aórticas. Incidentalmente se observa una imagen hipodensa hepática en el segmento VII, ovalada, de 18 mm, que puede corresponder a una formación quistica.

Impresión:
Examen negativo para tromboembolismo pulmonar actual. Atelectasia y foco de condensación en base pulmonar izquierda. Cardiomegalia. Probable formación quística hepática.